TOMOGRAFÍA COMPUTADA DE TÓRAX

DESCRIPCIÓN DE HALLAZGOS:
Árbol traqueo-bronquial principal permeable. Parénquima pulmonar sin imágenes de condensación ni nódulos. Cisura accesoria en el lóbulo superior izquierdo. Superficies pleurales y pericardio sin alteraciones. Corazón de tamaño conservado. Calcificación de arterias coronarias. Grandes vasos mediastínicos permeables. Leve dilatación de la aorta ascendente hasta 41 mm. Algunas placas de ateroma calcificadas en el arco aórtico, aorta descendente y subclavia izquierda. No se identifica linfonodos mediastínicos aumentado de tamaño. Linfonodos de hasta 5 mm en cadenas mamarias internas, inespecíficos y sin cambios. No identifico lesiones óseas traumáticas ni destructivas en el esqueleto torácico. Leves cambios degenerativos de la columna vertebral. Reservorio de quimioterapia pectoral derecho, con extremo de catéter en vena cava superior.

IMPRESIÓN:
Sin evidencias de diseminación torácica de primario conocido. Ateromatosis aortocoronaria. Dilatación de la aorta ascendente.